Descripción de hallazgos:
Los nódulos visualizados en examen del 14 de enero del 2010 no presentan cambios en su tamaño, morfología ni densidad. No han aparecido otros nódulos. Enfisema centrolobulillar y paraseptal. En el mediastino los grandes vasos presentan configuración y calibre conservado. Ateromatosis aórtica. Corazón de tamaño normal Linfonodos mediastínicos de tamaño normal. La imagen quística descrita en situación yuxtafrénica izquierda no presenta variaciones. IMRESIÓN TOMOGRÁFICA: Nódulos pulmonares bilaterales sin cambios al comparar con estudio anterior. Lesión quística yuxtafrénica izquierda también sin cambios. Enfisema pulmonar.